TC DE TÓRAX
DESCRIPCIÓN DE HALLAZGOS: Flap de diseccion arterial que nace desde el cayado aórtico en su región distal a la subclavia izquierda y que desciende de manera espiroidea, sin compromiso de las ramas aórticas viscerales. Las arterias iliacas comunes, iliacas internas e iliacas externas permeables y de calibre conservado. Tronco celiaco y arteria mesentérica superior permeables, sin áreas de estenosis. Arteria mesentérica inferior permeable. Arterias renales permeables, de calibre conservado, sin áreas de estenosis. No se observan formaciones aneurismáticas. Eje porto-espleno-mesentérico y venas hepáticas permeables. Vena cava inferior y venas iliacas comunes, iliacas internas e iliacas externas permeables, de calibre y trayecto normales. Hígado de forma, tamaño y densidad normales, sin lesiones focales. Vía biliar de calibre normal. Vesícula biliar distendida, de pared fina, con contenido homogéneo. Páncreas, bazo, riñones y glándulas suprarrenales de forma y tamaño normales. No se observa nefrolitiasis ni hidronefrosis.
IMPRESIÓN DIAGNÓSTICA: Diseccion aortica tipo B con flap de diseccion que no compromete las principales ramas viscerales.